Hallazgos: Vía aérea principal permeable. Pulmones bien insuflados. No se observa focos de condensación. Nódulo pulmonar sólido de 3 mm en el segmento anterior del lóbulo superior izquierdo. Atelectasias subsegmentarias en los segmentos basales posterior y lateral del lóbulo inferior izquierdo, en el lóbulo medio y la língula. Superficies pleurales y pericardio sin alteraciones. Corazón de tamaño normal. Placas de ateroma parcialmente calcificadas en aorta y troncos supraaórticos Tronco de la arteria pulmonar aumentado de calibre, mide hasta 32 mm. No se observan adenopatías en mediastino ni a nivel axilar. Esqueleto torácico sin lesiones traumáticas ni infiltrativas. Espondilosis dorsal multisegmentaria.
Impresión diagnóstica: Nódulo pulmonar sólido izquierdo, inespecífico. Dilatación del tronco de la arteria pulmonar. Ateromatosis calcificada aórtica y de troncos supraaórticos.